DESCRIPCIÓN DE HALLAZGOS: Vía aérea principal permeable. No se observa focos de condensación ni nódulos pulmonares. Opacidades en vidrio esmerilado bibasales, impresionan hipoventilatorias. No se observa derrame pleural. Grandes vasos mediastínicos permeables y de calibre normal. Corazón de tamaño normal, no se observa derrame pericárdico ni adenopatías. Sin lesiones óseas de carácter destructivo.
IMPRESIÓN DIAGNÓSTICA: Sin evidencia de diseminación torácica.